Tomografía computada de tórax

Descripción de hallazgos:
Árbol traqueo-bronquial principal permeable. Persiste la lesión en segmento apical LSD, de similares características y estable en tamaño, que según antecedentes y estudios previos, corresponde a quiste hidatídico. Persisten también los signos de rotura que se caracteriza por deformidad de la pared y reacción del parénquima adyacente . El bronquio del segmento apical se observa ocupado y podría estar comunicado con el quiste. No se observan imágenes de condensación ni nódulos sospechosos. Atelectasias subsegmentarias y bronquiectasias aisladas en segmento anterior del LSD, presentes previamente. Superficies pleurales y pericardio sin alteraciones. Corazón de tamaño normal. Grandes vasos mediastínicos de trayecto y calibre normales. Ateromatosis cálcica aorto-coronaria, con compromiso de vasos supraorticos. Linfonodos en mediastino superior y paratraqueales derechos de hasta 9 mm, posiblemente reactivos, sin cambios. Esqueleto torácico sin lesiones. Nódulo suprarrenal derecho, sin cambios.

Impresión diagnóstica:
Quiste hidatídico pulmonar derecho, complicado, sin cambios significativos respecto a examen previo. Ateromatosis cálcica aorto-coronaria